Hallazgos:
Tráquea y bronquios principales permeables, tráqueocele lateral derecho sin significado patológico. Adecuada insuflación pulmonar. Enfisema pulmonar leve de distribución homogénea. Superficies pleurales normales, sin derrame pleural. Pericardio fino, y sin derrame. No observo adenopatías mediastínicas. Corazón y grandes vasos del mediastino presentan calibre y trayecto dentro de límites normales.

Impresión:
Enfisema pulmonar, de carácter leve.